HALLAZGOS: Tráquea y bronquios principales permeables. Pulmones bien insuflados, no se observan focos de condensación. Nódulo calcificado de 5 mm en el segmento basal posterior del lóbulo inferior derecho. Persiste sin variaciones nódulo de 2 mm en el segmento apico posterior del lóbulo superior izquierdo. Corazón de tamaño normal. Grandes vasos mediastínicos de configuración y calibre normal. No se observan adenopatías mediastínicas. Engrosamientos pleurales posteriores derechos, sin variaciones. No se observa derrame pleural ni neumotórax.
IMPRESIÓN: Pequeño nódulo del lóbulo superior izquierdo, de aspecto indeterminado, sin cambios respecto a examen previo. Nódulo calcificado del lóbulo inferior derecho, de aspecto benigno. Placas de engrosamiento pleural a derecha, de aspecto inespecifico.